Informe de TC de tórax
Hallazgos: Examen técnicamente adecuado, con buena opacificación de la arteria pulmonar y sus ramas. No se observan defectos de llene en el árbol arterial pulmonar compatibles con trombos. Tronco de la arteria pulmonar de 26 mm de diámetro. Cámaras cardiacas de tamaño conservado, con relación VD/VI < 1. Grandes vasos mediastínicos sin alteraciones, con cambios post quirúrgicos de la arteria y venas pulmonares derechas. Cambios post quirúrgicos de pleuroneumonectomía derecha, con una cavidad que está ocupada mayoritariamente por líquido y en una menor proporción por gas. Colgajo muscular en el tercio inferior del hemitórax derecho con oclusión parcial de la ventana torácica, con salida de contenido líquido y gas hacia el tejido intermuscular y celular subcutáneo, sin cambios. Árbol traqueo-bronquial principal permeable. Pulmón izquierdo hipoinsuflado. Han disminuido las opacidades en vidrio esmerilado de predominio peribroncovascular, descritas en el examen anterior. No se identifican focos de condensación ni nódulos mayores a 5 mm. Corazón de tamaño normal. Leve derrame pericárdico de menor cuantía en comparación a examen previo. Esqueleto torácico sin lesiones destructivas, con resección de la 4° y 5º costilla derecha con un rasgo de fractura en la 5°, 7° y 8° costilla derecha. No se observan linfonodos mediastínicos aumentados de tamaño.
Impresión: Examen sin evidencias de tromboembolismo pulmonar. Cambios post quirúrgicos de pleuroneumonectomía derecha, sin cambios respecto al estudio previo. Ventana torácica con oclusión parcial por colgajo muscular con salida de líquido y gas hacia la pared torácica, sin cambios respecto al estudio previo.